Informe de TC de tórax
Hallazgos: Árbol traqueobronquial principal permeable. En ambos pulmones se observa aumento atenuación en vidrio esmerilado de predominio inferior con leve retículo de ubicación central y periférica. Se asocia a algunas bandas parenquimatosas y leve aspecto arrosariado de los bronquios subsegmentarios. No se observa panalización o masas fibrosas fibrosas. Nódulos poligonales y alargados de hasta 12 mm en el segmento basal lateral del LII, con características de linfonodo pulmonar. No se observan focos de condensación ni nódulos mayores de 5 mm. No se identifica derrame pleural ni pericárdico. Corazón de tamaño normal. Grandes vasos mediastínicos de calibre conservado. No se observan linfonodos mediastínicos aumentados de tamaño. Esqueleto torácico sin lesiones de aspecto agresivo. Disminución de la densidad hepática. Colelitiasis.
Impresión: Persistencia de opacidades en vidrio esmerilado y reticulo bilateral que pueden corresponder a una fase recuperativa o proliferativa de injuria pulmonar por COVID-19, sin embargo no es posible estimar la reversibilidad de estos cambios, por lo que se sugiere controlar. Esteatois hepática.